DESCRIPCIÓN DE HALLAZGOS: Árbol traqueo-bronquial principal permeable. Leve engrosamiento de la pared bronquial. Secreciones en los bronquios fuentes. Engrosamiento del intersticio intralobulillar asociado a bronquielectasias y bronquiectasias por tracción y leve vidrio esmerilado de predominio en lóbulos inferiores y en la periferia pulmonar, sin panalización como rasgo predominante. Además, también se observa algunos pequeños focos de fibrosis peribroncovascular bilaterales. Áreas de atrapamiento aéreo, más evidentes en la secuencia en espiración. No se identifica focos de condensación ni nódulos de carácter sospechoso. Micronódulos subpleurales calcificados, benignos. Corazón de tamaño normal. Calcificaciones en arterias coronarias. Grandes vasos mediastínicos de trayecto y calibre normal. No se observa linfonodos mediastínicos aumentados de tamaño. Pequeñas adenopatías hiliares derechas hasta 10 mm. Cambios degenerativos de columna dorsal. Sin lesiones óseas infiltrativas. Hernia hiatal por deslizamiento, con fondo gástrico ascendido al tórax. Nódulo hipodenso exofítico renal derecho de aspecto quístico.
IMPRESIÓN: Enfermedad pulmonar difusa, con elementos de fibrosis y signos de bronquiolitis constrictiva. Estos hallazgos son posibles de encontrar tanto en el compromiso pulmonar relacionado con enfermedad de base (AR) como en neumonitis por hipersensibilidad en etapa crónica. Hernia hiatal. Ateromatosis coronaria.